DESCRIPCIÓN DE HALLAZGOS: Árbol tráqueo-bronquial principal permeable. Campos pulmonares sin imágenes de condensación. Dos nódulos de 3 y 2 mm basal derecho (Im 111 y 122). Nódulo de 4.5 mm basal izquierdo (Im 136). Nódulos de 3 y 5 mm en el LSI (Im 72 y 34) Enfisema centrolobulillar y paraseptal de predominio en lóbulos superiores. Grandes vasos mediastínicos de trayecto y calibre normal. Ateromatosis calcificada aortica. Como variante anatómica se aprecia un lóbulo de la vena ácigos, con el cayado que discurre por la cisura accesoria. Suturas a nivel del tercio inferior del esófago. No se observa linfonodos mediastínicos aumentados de tamaño, linfonodo prominente en ventana aortopulmonar de 6mm de diámetro. No se observa derrame pleural. Corazón de tamaño normal.
IMPRESIÓN DIAGNÓSTICA: Pequeños nódulos pulmonares de naturaleza indeterminada. Enfisema centrolobulillar y paraseptal en lóbulos superiores. Ateromatosis aórtica.